Descripción de hallazgos:
Tráquea y bronquios permeables, de calibre normal. En el parénquima se observan incontables nódulos bilaterales pequeños que varían entre 1 y 4 mm. de diámetro, distribuidos al azar, y se asocian a algunos focos de relleno alveolar basal bilateral. No se observa derrame pleural. Grandes vasos del mediastino de trayecto y calibre conservado. Placas de ateroma calcificada en la pared aórtica y en arterias coronarias. Corazón de tamaño normal. Pericardio sin alteraciones. Linfonodos hiliares y mediastínicos de tamaño normal. Osteopenia difusa y aplastamiento del cuerpos vertebrales de T10,T12 , L1 y L2.

Impresión diagnóstica:
Incontables nódulos bilaterales compatibles con una tuberculosis miliar. Arterio-esclerosis aórtica y coronaria. Aplastamientos de cuerpos vertebrales dorsales, con mayor probabilidad en el contexto de osteopenia.